TC de tórax

Descripción de hallazgos:
Árbol traqueo-bronquial principal permeable. Calcificaciones parietales de bronquios lobares izquierdos. Bronquiectasias arrosariadas en el segmento anterior del lóbulo superior derecho, en la língula y del segmento basal anteromedial izquierdo., de mayor tamaño y más evidentes en la língula. Escasas opacidades centrolobulillares periféricas. Pulmones adecuadamente insuflados. Nódulo sólido de contornos irregulares de 8 mm, en el segmento ápico-posterior del lóbulo superior izquierdo (imagen 57). Otro de 7 mm en el segmento superior del lóbulo inferior derecho (imagen 131). Pequeño nódulo calcificado de 2 mm en el lóbulo medio, de aspecto benigno. Pequeños nódulos peribroncovasculares, menores de 3 mm, en el segmento medial del lóbulo medio. Pequeño foco de vidrio esmerilado en el segmento basal anteromedial izquierdo. No se observan focos de condensación. Superficies pleurales y pericardio sin alteraciones. Corazón de tamaño normal. Calcificaciones coronarias. Grandes vasos mediastínicos de trayecto y calibre normales. Ateromatosis cálcica del arco aórtico y aorta descendente. Linfonodos hiliares y mediastínicos de tamaño normal. Foco de enostosis en el cuerpo vertebral de T12. No se observan lesiones óseas de aspecto agresivo. Quistes hepáticos y pequeño granuloma calcificado.

Impresión diagnóstica:
Bronquiectasias bilaterales, mayores en la língula. Pequeño foco de vidrio esmerilado en el lóbulo inferior izquierdo posiblemente inflamatorio. Nódulos pulmonares inespecíficos. Ateromatosis aortocoronaria.